HALLAZGOS: Examen limitado por artefacto de movimiento respiratorio. Árbol traqueo-bronquial principal permeable. Pulmones adecuadamente insuflados, sin focos de condensación ni nódulos mayores a 6 mm. Bandas atelectásicas subsegmentarias basales bilaterales y segmento posterior del LSD.. Superficies pleurales y pericardio sin alteraciones. Corazón de tamaño normal. Grandes vasos mediastínicos de trayecto y calibre normales. Arco aórtico bovino, algunas placas de ateroma calcificadas en el cayado aórtico y en la aorta descendente. No se observan linfonodos mediastínicos aumentados de tamaño. Fractura antigua del aspecto lateral de la quinta costilla izquierda. Fracturas de rasgo simple, agudas, en el aspecto lateral de la 8ava y 9na costillas izquierdas. Espondilosis dorsal multisegmentaria. Esófago distendido con contenido líquido. Pequeña hernia diafragmática.
IMPRESIÓN: Fracturas de aspecto reciente de los octavo y noveno arcos costales izquierdos. Ateromatosis aórtica. Pequeña hernia hiatal por deslizamiento.